Tomografía computada de tórax
Hallazgos: Árbol traqueo bronquial principal permeable. Pulmones adecuadamente insuflados, sin imágenes de condensación ni nódulos mayores a 4 mm. Superficies pleurales y pericardio sin alteraciones. Corazón de tamaño normal. Grandes vasos mediastínicos de trayecto y calibre normales. Aorta con placas de ateroma parcialmente calcificadas parietales. No se observa linfonodos mediastínicos aumentados de tamaño. Espondilosis dorsal, no se observa lesiones óseas traumáticas ni infiltrativas. Pequeño nódulo hipodenso tiroideo izquierdo de 7 mm.
Impresión diagnóstica: Sin hallazgos de diseminación torácica.